INFORME DE TC DE TÓRAX
HALLAZGOS: Árbol tráqueo-bronquial principal permeable, tubo endotraqueal con extremo distal a 5 cms de carina, traquea levemente aumentada de tamaño hasta 28mm. secreciones adosadas a bronquio izquierdo. Grandes vasos mediastínicos de trayecto y calibre normal. Catéteres venosos centrales yugular y subclavio derechos con extremo distal en vena cava superior. Se observa en comparación con estudio previo aumento de la densidad del parénquima pulmonar en vidrio esmerilado, de forma difusa. Foco de condensación y atelectasia del lóbulo inferior derecho, mayor que en estudio previo. Han disminuido de densidad los focos de segmento posterior del LSD y apicoposterior del LSI. Leve aumento de derrame pleural derecho, derrame laminar izquierdo estable. No se observa linfonodos mediastínicos aumentados de tamaño. Sonda nasogástica con extremo distal bien posicionado. Corazón de tamaño normal.
IMPRESIÓN: Control de neumonia multifocal con aumento de componente vidrio esmerilado, y atelectasia del LID con respecto a estudio previo. Los focos de consolidación en lóbulos superiores tienen menor densidad. Leve aumento de derrame pleural derecho.